INFORME DE TC DE TÓRAX
HALLAZGOS: Arbol traqueobronquial principal permeable. Placas calcificadas en las paredes aórticas. Tronco de la arteria pulmonar de calibre normal. Linfonodo paracardiaco derecho de 12 mm de diámetro. Nódulo de 5 mm de diámetro en el segmento anterior del lóbulo superior derecho. Nódulo paracisural de 3 mm de diámetro en el segmento lateral del lóbulo medio . Nódulo periférico de 2 mm de diámetro en el segmento basal lateral del lóbulo inferior derecho. Nódulo de 5 mm de diámetro en el segmento basal posterior del lóbulo inferior izquierdo. Nódulo de 4 mm de diámetro paracisural en el segmento lingular inferior. Cámaras cardiacas de tamaño normal.
IMPRESIÓN: Pequeños nódulos pulmonares de naturaleza indeterminada.